TOMOGRAFÍA COMPUTADA DE TÓRAX

HALLAZGOS:
Pulmones poco insuflados, atelectasia pasiva-compresiva de los segmentos basales de ambos lóbulos inferiores, en relación a moderado derrame pleural lateral sin realce significativo de las hojas pleurales. La aorta y la arteria pulmonar son de calibre normal. Corazón de tamaño normal. Catéter de hemodiálisis supraclavio derecho, con extremo distal insinuado en la vena cava inferior. Hay una vía venosa central en la vena yugular izquierda, se dirige hacia cefálico por esta misma vena. No observo lesiones óseas. Catéter de drenaje tipo pigtail en espacio perihepatico derecho.

IMPRESIÓN DIAGNÓSTICA:
Mal posición de catéter venoso yugular izquierdo (hacia cefálico). Derrame pleural bilateral. Atelectasia pasiva de ambas bases.